Informe de TC de tórax

Hallazgos:
Árbol tráqueo-bronquial principal permeable. Grandes vasos mediastínicos de trayecto y calibre normal. Aorta elongada con calcificaciones del arco aórtico. Calcificaciones de arterias coronarias. Pulmones bien insuflados, sin sombras de condensación. En segmento apical del lóbulo superior derecho, se observa masa lobulada que mide 3,6 x 4 x 4,9 cm en los ejes transverso, anteroposterior y longitudinal respectivamente, que contacta la superficie pleural, sin invadir la pared torácica. Nódulo en segmento apical derecho de 5 mm de diámetro. Nódulo de 5 mm en el segmento posterior del LSD y otro de 3 mm en este mismo segmento. Nódulo de 3 mm en el segmento apicoposterior del LSI. No se observa derrame pleural. Engrosamiento nodular de la pleura de 11 mm en relación al segmento anterior del LSD. No se observa linfonodos mediastínicos aumentados de tamaño. Corazón de tamaño normal. Signos de espondilosis dorsal.

Impresión diagnóstica:
Masa pulmonar apical derecha. Plantea el diagnóstico diferencial entre una metástasis y un primario pulmonar. Se sugiere estudio histológico. Pequeños nódulos pulmonares de naturaleza indeterminada. Pequeño engrosamiento nodular de la pleura derecha. Ateromatosis aórtica y coronaria. Espondilosis dorsal.